Informe de TC de tórax

Hallazgos:
Examen técnicamente adecuado, con buena opacificación de la arteria pulmonar y sus ramas. No se observan defectos de llene en el árbol arterial pulmonar compatibles con trombos. Tronco de la arteria pulmonar de 24 mm de diámetro. Corazón de tamaño conservado. Relación VD/VI menor a 1. Calcificaciones coronarias. Aorta torácica de calibre conservad, con placas calcificadas en aorta ascendente, arco y aorta descendente. También los vasos supraaórticos se muestran placas parietales calcificadas y se observan elongados. Linfonodos mediastínicos menores de 10 mm. Superficies pleurales y pericardio sin alteraciones. Árbol traqueo-bronquial principal permeable. Atelectasia cicatricial que compromete principalmente los segmentos apical y posterior del lóbulo superior derecho, asociado a bronquiectasias cilíndricas y quísticas, con algunas calcificaciones y pérdida de volumen. Bandas atelectásicas subsegmentarias basales bilaterales. No observo focos de condensación. Retículo subpleural y engrosamiento de los septos bilateral inespecífico, de predominio hacia las bases, que no ha variado significativamente respecto estudio de 2014. Fractura y aplastamiento de cuerpos vertebrales dorsales T2, T9 yT12 y fractura con hundimiento de plataformas vertebrales de algunos otros cuerpos vertebrales dorsales. Lesión esclerótica en manubrio esternal, que no ha variado significativamente.

Impresión diagnóstica:
Examen sin evidencias de tromboembolismo pulmonar. Bronquiectasias y atelectasia cicatricial en lóbulo superior derecho. Ateromatosis aórtica, de vasos coronarios y troncos supraaórticos. Fracturas antiguas por aplastamiento y hundimiento de plataformas articulares en cuerpos vertebrales dorsales.